INFORME DE TC DE TÓRAX

HALLAZGOS:
Traquea y bronquios principales de calibre conservado Aorta, tronco de arteria pulmonar y vasos supraaorticos de calibre normal. Densidades de aspecto cicatricial en el vértice del lobulo superior izquierdo y en lobulo medio. Pequeño nodulo calcificado en el lobulo superior izquierdo, de aspecto benigno. No se observa focos de condensación ni derrame pleural No se observan linfonodos mediastinicos aumentados de tamaño Cavidades cardiacas sin alteraciones

IMPRESIÓN:
Sin signos sugerentes de diseminacion intratoracica de su enfermedad de base.